Tomografía computada de tórax

Descripción de hallazgos:
Árbol tráqueo-bronquial principal permeable. Pulmones bien insuflados, se observan opacidades reticulares difusas bilaterales periféricas asociado a bronquiolectasias por tracción, sin una clara gradiente ápico basal. Algunos focos de incipiente panalización a nivel de lóbulo medio y márgenes inferiores de los segmentos basales posteriores. No se observan nódulos sospechosos. No se observa derrame pleural. No se observa linfonodos mediastínicos aumentados de tamaño. Grandes vasos mediastínicos de trayecto y calibre normal. Placas ateromatosas calcificadas aorticas y de vasos supra aórticos. Corazón de tamaño normal. No se observa derrame pericardico. No se observan lesiones óseas destructivas. Suturas metalicas de esternotomia continuas. Nódulo tiroideo izquierdo hipovascular de 11mm.

Impresión diagnóstica:
Enfermedad pulmonar difusa con elementos de fibrosis, con algunos signos de UIP. Ateromatosis cálcica aortica. Nódulo tiroideo izquierdo.